TC de tórax

Descripción de hallazgos:
Árbol traqueo-bronquial principal permeable. Neumotórax izquierdo de leve cuantía. Derrame pleural laminar izquierdo. Parénquima pulmonar sin imágenes de condensación. Leves opacidades en bandas en el aspecto posterior del LII, en probable contexto de hipoinsuflación. Nódulo sólido en la cisura mayor derecha de 7 mm. Nódulo sólido en el segmento medial del lóbulo medio de 4 mm. Nódulo sólido periférico en el segmento basal lateral del LID de 4 mm. Corazón de tamaño normal. No se observa derrame pericardico. Grandes vasos mediastínicos de trayecto y calibre normales. No se observan linfonodos mediastínicos aumentados de tamaño. Fractura transversa no desplazada en el arco lateral de la 7ª costilla izquierda. Fractura conminuta del cuerpo de la escápula izquierda, con rasgo de fractura que se extiende hasta su borde lateral, con desplazamiento en sentido superolateral de la porción inferior de esta.

Impresión:
Neumotórax izquierdo de leve cuantía asociado a derrame pleural ipsilateral laminar. Nódulos pulmonares de aspecto indeterminado. Fractura costal y escapular izquierdas, con las características antes descritas.